Descripción de hallazgos: Árbol traqueo-bronquial principal permeable. Áreas parcheadas de vidrio esmerilado en todos lóbulos de predominio periférico y peribroncovascular, algunas de ellas con pequeños focos de condensación en los segmentos basales del lóbulo inferior derecho. Imágenes reticulares y bronquielectasias acompañando a las opacidades en vidrio esmerilado. No se identifican nódulos sospechosos. Superficies pleurales y pericardio sin alteraciones. Corazón de tamaño normal. Ateromatosis coronaria Grandes vasos mediastínicos de trayecto y calibre normales. Ateromatosis aórtica. No se observan linfonodos mediastínicos aumentados de tamaño. Esqueleto torácico sin lesiones aspecto agresivo.
Impresión diagnóstica: Hallazgos altamente sugerentes de neumonía COVID 19. Ateromatosis aortocoronaria.